Tomografía computada de tórax

Hallazgos:
Corazón y principales estructuras vasculares mediastínicas de calibre normal. No observo linfoadenopatías hiliares, ni mediastínicas. No hay derrame ni engrosamientos pleurales, o pericárdico. La tráquea y los grandes bronquios son de calibre normal, permeables. Parénquima pulmonar de volumen y arquitectura conservados, no se demostró nódulos sospechosos, no hay signos de enfermedad pulmonar intersticial.

Impresión:
Sin hallazgos de significado patológico.